TC de tórax
Hallazgos: Árbol traqueo-bronquial principal permeable. No se observa foco de condensación. Leve mayor tamaño de los nódulos sólidos ya conocidos, el del segmento medial del lóbulo medio, mide actualmente 12 mm (imagen 176), el del segmento basal medial del lóbulo inferior derecho actualmente mide 7 mm (imagen 160), el del segmento lingular mide 22 mm (imagen 133) y en el segmento superior del lóbulo inferior izquierdo mide 12 mm (imagen 126). Estabilidad del nódulo sólido en el segmento posterior del lóbulo superior derecho (imagen 89). No han aparecido nuevos nódulos. No hay derrame pleural. Corazón de tamaño normal. Pericardio sin alteraciones. Grandes vasos mediastínicos de trayecto y calibre conservados. No se observan adenopatías mediastínicas ni axilares. En el esqueleto torácico no han aparecido lesiones destructivas. Reservorio de quimioterapia en región pectoral derecha con extremo distal de catéter en vena cava superior. Nódulos tiroideos bilaterales sin cambios.
Impresión diagnóstica: Progresión en el tamaño de los nódulos pulmonares bilaterales.